TC de tórax

Hallazgos:
Tráquea y bronquios principales permeables. Signos de lobectomía inferior izquierda. No se observa focos de condensación ni nódulos pulmonares de aspecto sospechoso. Dos pequeños nódulos subpleurales basales derechos, que han permanecido estables desde 2012. Engrosamiento pleuropulmonar apical bilateral, estable. Discreto engrosamiento pleural basal izquierdo, con líquido laminar, de aspecto residual. Grandes vasos mediastínicos permeables y de calibre normal. Dilatación de arterias bronquiales desde la aorta descendente proximal hasta 2,5 mm. Corazón de tamaño normal. No se observa derrame pericárdico. Linfonodos mediastínicos de tamaño normal. No se observa adenopatías hiliares ni axilares. Esqueleto torácico sin lesiones destructivas. Pequeña calcificación gruesa en región mamaria izquierda.

Impresión diagnóstica:
Sin evidencias de recidiva o diseminación torácica.